Informe de TC de tórax

Antecedentes clínicos:
Enfermedad renal crónica con disfunción de catéter. Síndrome febril. Dolor dorsolumbar.

Descripción de hallazgos:
Árbol traqueo-bronquial principal permeable. No se identifica focos de condensación ni nódulos sospechosos. Compromiso en vidrio esmerilado bilateral perihiliar asociado a engrosamiento intersticial liso y derrame pleural bilateral leve, mayor a derecha. Atelectasia basal posterior derecha. Grandes vasos mediastínicos de trayecto y calibre normales. Calcificaciones parietales aórticas. El tronco de la arteria pulmonar es de calibre normal. Pequeño defecto hipodenso central en rama de arteria pulmonar subsegmentaria basal posterior del lóbulo inferior derecho, sugerente de trombo, en este estudio no angiográfico. Corazón de tamaño normal, con algunas calcificaciones coronarias. No se identifica derrame pericárdico. Dos adenopatías paratraqueales superiores derechas de hasta 10 mm. Linfonodos hiliares derechos de hasta 8 mm. No se identifica lesiones traumáticas ni destructivas en el tórax. Espondilosis dorsal.

Impresión diagnóstica:
Signos de leve edema pulmonar. Leve derrame pleural bilateral mayor derecha. Adenopatías paratraqueales superiores derechas, inespecíficas. Leve ateromatosis aortocoronaria. Pequeño tromboembolismo pulmonar subsegmentario basal derecho, sin signos de sobrecarga ventricular derecha.